TC de tórax
Descripción de hallazgos: Árbol tráqueo-bronquial principal permeable. Tubo endotraqueal a 5 mm de la carina. Grandes vasos mediastínicos de trayecto y calibre normal. Linea venosa yugular derecha cuyo extremo distal se ubica en vena cava superior. Pulmones bien insuflados, con condensaciones bilaterales de segmentos pulmonares posterior, compatible con aspiración. No se observa derrame pleural. No se observa linfonodos mediastínicos aumentados de tamaño. Corazón de tamaño normal. Ateromatosis coronaria.
Impresión diagnóstica: Condensaciones bilaterales de segmentos pulmonares posterior, compatible con aspiración. Ateromatosis aortica y coronaria.